TC de tórax

Descripción de hallazgos:
Aorta torácica de calibre normal, 31 mm segmento ascendente y 24 mm el descendente. No hay calcificaciones ni placas ateromatosas de relevancia en la aorta. Segmento descendente levemente tortuoso. Arco aortico de ramificación convencional, troncos supraorticos permeables. Extensa ateromatosis cálcica de arteria coronaria izquierda, con su rama descendente anterior y circunfleja y arteria coronaria derecha, con stents en estos últimos dos vasos. Árbol traqueo bronquial principal permeable. Como variante anatómica se observa nacimiento del bronquio por el segmento basal medial del lóbulo inferior derecho a partir del bronquio para el lóbulo medio. Pulmones adecuadamente insuflados, sin imágenes de condensación ni nódulos pulmonares. Superficies pleurales y pericardio sin alteraciones. Corazón de tamaño normal. Grandes vasos mediastínicos de trayecto y calibre normales. El tronco de la arteria pulmonar mide 23 mm. No se observan defectos de llene a nivel del árbol de la arteria pulmonar, compatible con trombos. No se observan linfonodos mediastínicos aumentados de tamaño. Esqueleto torácico sin alteraciones. No hay contacto directo del esternón a estructuras cardiovasculares mayores.

Impresión:
Extensa ateromatosis coronaria.